Informe de TC de tórax
Hallazgos: Tráquea y bronquios permeables, de calibre conservado. La opacidad visible en la radiografía corresponde a un pequeño foco de condensación en el segmento basal anteromedial del lóbulo inferior izquierdo, periférico asociado a densidades lineales de aspecto atelectásico. No se observan otros focos de condensación ni nódulos. Superficies pleurales normales, sin derrame. Grandes vasos del mediastino de trayecto y calibre conservado. Placas de calcio a la pared aórtica. Corazón de tamaño normal. No se observan linfonodos hiliares o mediastínicos aumentados de tamaño. Pequeña hernia hiatal por deslizamiento. No se identifican lesiones óseas. Espondilosis dorsal.
Impresión: Pequeño foco de condensación en el lóbulo inferior izquierdo. Hernia hiatal.